Informe de TC de tórax
Descripción de hallazgos: Árbol traqueobronquial principal permeable. Parénquima pulmonar sin imágenes de condensación ni nódulos sospechosos. Atelectasia parcial del lóbulo medio. Superficies pleurales y pericardio sin alteraciones. Corazón de tamaño conservado. Grandes vasos mediastínicos de trayecto calibre conservado. Dilatación esofágica todos sus segmentos torácico, sin engrosamiento parietal evidente ni alteraciones del tejido adiposo circundante, presenta contenido líquido. No se observa linfonodos mediastínicos aumentado de tamaño. Estructura ósea visible sin lesiones traumáticas ni destructivas evidentes.
Impresión: Atelectasia parcial del lóbulo medio. Dilatación esofágica.